TC DE TÓRAX
HALLAZGOS: Hepatectomía derecha por angioma gigante, resección de nódulos pulmonares. Se compara con examen de junio de 2018. Hallazgos. Vía aérea principal permeable. Cambios quirúrgicos en el pulmón izquierdo. No se observa focos de condensación ni nódulos pulmonares de morfología sospechosa. Tampoco derrame pleural. Grandes vasos mediastínicos permeables y de calibre normal. Corazón de tamaño normal, no se observa derrame pericárdico, tampoco adenopatías. Calcificación puntiforme mamaria izquierda. Sin lesiones óseas de carácter destructivo.
IMPRESIÓN: Sin hallazgos patológicos.